TC de tórax

Antecedentes clínicos de Ca testicular en control. Tromboembolismo pulmonar en 2017, disnea leve. Se dispone de tomografía computada de octubre del 2018 para comparar. Hallazgos. Tráquea y bronquios de calibre normal, permeables. No se han agregado nódulos pulmonares ni áreas de condensación. No hay evidencias de derrame pleural. Bandas atelectásicas basales izquierdas. Corazón de tamaño normal. Arteria pulmonar de calibre normal. Aorta de calibre y trayecto normales. Reservorio de quimioterapia pectoral derecho, con extremo de catéter con extremo distal en vena cava superior. No se identifican adenopatías en mediastino. Linfonodos calcificados axilares izquierdos. No se han agregado lesiones óseas.

Impresión:
Examen sin evidencias de diseminación.